TC de tórax
Hallazgos: Examen técnicamente adecuado, con buena opacificación de la arteria pulmonar y sus ramas. No se observa defectos de llene en las ramas de la arteria pulmonar. Tronco de la arteria pulmonar de 24 mm de diámetro. Cámaras cardiacas de tamaño conservado, con relación VD/VI < 1. Pericardio sin alteraciones. Grandes vasos mediastínicos de trayecto y calibre normal, con leve ateromatosis aórtica. No se identifica linfonodos mediastínicos aumentados de tamaño. Adenopatías hiliares izquierdas y prevascular sin cambios significativos. No se observa derrame pleural. Tráquea y bronquios principales permeables. Persiste leve engrosamiento difuso de las paredes bronquiales. No se observan imágenes de condensación. Opacidades reticulares y atelectasias subsegmentarias que impresionan como fenómenos hipoventilatorios. Pequeño quiste pulmonar basal izquierdo y nódulo sólido de 6 mm en el segmento basal posterior del lóbulo inferior izquierdo, ambos sin cambios significativos. Resto del estudio sin cambios significativos.
Impresión diagnóstica: Examen sin evidencia de tromboembolismo pulmonar agudo. Resto de examen sin cambios significativos en comparación a examen previo.